TOMOGRAFÍA COMPUTADA DE TÓRAX
HALLAZGOS: Se logra adecuado contraste a nivel de aorta ascendente , arco y aorta descendente. Las dimensiones de los distintos segmentos de la aorta son: Plano valvular: 29 mm Senos: 41 mm Union sinotubular: 36 mm Aorta ascendente: 45 mm Arco aortico proximal: 25 mm Arco aortico distal: 18 mm Istmo: 21 mm No se observan signos sugerentes de disección aortica. Existe alteración en la disposición habitual de los vasos supraaorticos, la arteria subclavia izquierda emerge en situación más posterior del trayecto del arco aórtico. Como variante se observa drenaje venoso anómalo parcial. La vena pulmonar anómala drena a derecha parte del territorio correspondiente al segmento posterior del LSD y segmento apical del LID, cruza el mediastino a nivel subcarinal donde recibe una rama venosa izquierda que drena parte del segmento lingular superior para desembocar finalmente en el tronco venoso braquiocefálico (vena inominada), Presenta cisura accesoria superior izquierda. Arteria pulmonar de calibre normal y no se observan defectos de llene sugerentes de trombos. Cámaras cardiacas de tamaño normal, sin desviación de septo y con relación VD/VI menor a 1. Árbol tráqueo-bronquial principal permeable. Pulmones bien insuflados, sin imágenes de condensación ni nódulos. Algunos septos engrosados basales de carácter inespecífico. No se observa derrame pleural. No se observa linfonodos mediastínicos aumentados de tamaño.
IMPRESIÓN DIAGNÓSTICA: Coartación aórtica dilatada. Aorta ascendente dilatada. Sin signos de disección aórtica. Drenaje venoso anómalo parcial que no determina sobrecarga de volumen derecho.